Informe de TC de tórax

Hallazgos:
Examen técnicamente adecuado, con buena opacificación de la arteria pulmonar y sus ramas. Defecto de llene central en rama subsegmentaria basal lateral del lóbulo inferior derecho compatible con trombo. Tronco de la arteria pulmonar de calibre normal, mide 19 mm de diámetro. Cámaras cardiacas de tamaño conservado, con relación VD/VI < 1. Pericardio sin alteraciones. Restantes vasos mediastínicos sin alteraciones. No se observan linfonodos mediastínicos aumentados de tamaño. Pequeños linfonodos hiliares derechos, inespecíficos. Extenso derrame pleural izquierdo que condiciona atelectasia casi completa del lóbulo inferior y de la língula. No se observa signos de loculación. Árbol traqueo-bronquial principal permeable. Nódulos pulmonares sólidos derechos de hasta 5 mm de distribución al azar. Algunas opacidades en vidrio esmerilado en el segmento anterior de lóbulo superior derecho, inespecíficas. Esqueleto torácico sin lesiones traumáticas ni infiltrativas evidentes. Espondilosis multisegmentaria dorsal. Aumento de tamaño de la glándula tiroides a expensas de lóbulo izquierdo, de aspecto multinodular, que provoca desplazamiento a derecha de la tráquea proximal y con extensión intratorácica.

Impresión:
Tromboembolismo pulmonar subsegmentario derecho de aspecto agudo, sin signos de sobrecarga ventricular derecha. Derrame pleural izquierdo severo. Nódulos pulmonares derechos sugerentes de implantes secundarios. Bocio nodular endotorácico.